Tomografía computada de tórax
Descripción de hallazgos: Árbol traqueo-bronquial principal permeable. No se observa focos de condensación. Nódulos sólidos de 3 mm en segmento lateral del lóbulo medio (imagen 145), de 5 mm (imagen 170) y de 3 mm (imagen 167) en el segmento superior del lóbulo inferior derecho. Nódulos sólidos poligonales, uno adyacente a la cisura mayor derecha de 6 mm (imagen 208), otro adyacente a la cisura mayor izquierda de 5 mm (imagen 89), otro en el segmento apicoposterior del lóbulo superior izquierdo de 5 mm (imagen 88) y tres en el segmento basal anteromedial del lóbulo inferior izquierdo, con uno de hasta 7 mm (imagen 244), que pueden corresponder a linfonodos intrapulmonares. Superficies pleurales y pericardio sin alteraciones. Corazón de tamaño normal. Grandes vasos mediastínicos de calibre conservado. No se observan linfonodos mediastínicos ni axilares mayores de 10 mm. Masa paravertebral izquierda de 51 x 30 mm en sus ejes axiales principales, con extensión cefalocaudal de 75 mm, que impresiona desplazar las arterias intercostales e insinuarse a través de los canales foraminales entre T8-T9 y T9-T10, con signos sugerentes de remodelación ósea.
Impresión diagnóstica: Masa paravertebral izquierda de aspecto neoplásico, considerar un origen linfoproliferativo. Considerar complementar evaluación con RM de estimarse necesario. Nódulos pulmonares sólidos indeterminados.